Informe de TC de tórax

Hallazgos:
Examen técnicamente adecuado, con buena opacificación de la arteria pulmonar y sus ramas. Defectos de llene hipodensos compatibles con trombos en ramas de la arteria pulmonar para los segmentos anterior y lingular superior del LSI, apical, anterior y posterior del LSD, segmento lateral del LM y segmentos basales del LID. Tronco de la arteria pulmonar de 41 mm de diámetro. Corazón levemente aumentado de tamaño, con signos de hipertrofia del ventrículo izquierdo.La relación VD/VI < 1. Grandes vasos mediastínicos de disposición normal. Moderada ateromatosis aórtica, afectando en especial la porción descendente.Compromiso ateromatoso coronario. Adenopatías paratraqueales superiores de hasta 12 mm de diámetro menor. Derrame pleural leve derecho. Leve derrame pericárdico. Árbol traqueo-bronquial principal permeable. Secreciones traqueales. Focos de condensación y atelectasia de base pleural en el segmento basal lateral del LID, basal posterior del LII y en el segmento lateral del lóbulo medio. Enfisema paraseptal y centrolobulillar. Esqueleto torácico sin lesiones traumáticas ni infiltrativas evidentes. Divertículo gástrico en el aspecto posterior del fondo, de 4cm.

Impresión:
Signos de tromboembolismo pulmonar agudo de ramas segmentarias bilaterales. Signos de hipertensión pulmonar.Focos de condensación y atelectasia sugerentes de zonas de infarto pulmonar. Enfisema pulmonar. Adenopatías mediastínicas paratraqueales superiores. Derrame pleural leve a derecha. Derrame pericárdico leve.Cardiomegalia. Ateromatosis aórtica y de arterias coronarias.